TC de tórax
Hallazgos: Examen técnicamente adecuado, con buena opacificación de la arteria pulmonar y sus ramas. No se observan defectos de llene en el árbol arterial pulmonar compatibles con trombos. Tronco de la arteria pulmonar de 21 mm de diámetro. Cámaras cardiacas de tamaño conservado, con relación VD/VI < 1. Defecto de llene con realce tras la administración del medio de contraste, compatible con trombo tumoral de la vena cava retrohepatica, con extensión hacia la aurícula derecha. Grandes vasos mediastínicos sin alteraciones. No se observan linfonodos mediastínicos aumentados de tamaño. Mínimo derrame pleural izquierdo. No se observa derrame pericárdico. Árbol traqueo-bronquial principal permeable. Opacidades pleuroapicales bilaterales, que impresionan de aspecto cicatricial. Atelectasias subsegmentarias del segmento lingular inferior del lóbulo superior izquierdo y hacia los segmentos basales de los lóbulos inferiores, mayor a izquierda. No se observa imágenes de condensación ni nódulos. Esqueleto torácico sin lesiones evidencia de lesiones óseas traumáticas ni destructivas.
Impresión: Examen sin evidencias de tromboembolismo pulmonar. Trombosis tumoral de la cava inferior con extensión hacia la aurícula derecha. Opacidades pleuro-apicales bilaterales, que impresionan de aspecto cicatricial. Atelectasias subsegmentarias bilaterales. Mínimo derrame pleural izquierdo.